Tomografía computada de tórax

Hallazgos:
Examen técnicamente adecuado, con buena opacificación de la arteria pulmonar y sus ramas. No se observan defectos de llene en el árbol arterial pulmonar compatibles con trombos. Tronco de la arteria pulmonar de 25 mm de diámetro. Cámaras cardiacas de tamaño conservado, con relación VD/VI < 1. Grandes vasos mediastínicos sin alteraciones. No se observan linfonodos mediastínicos aumentados de tamaño. Leve derrame pleural derecho. Superficie pericardio sin alteraciones. Árbol traqueo-bronquial principal permeable. Pulmones parcialmente insuflados. Extensa condensación del lóbulo inferior derecho y parte del medio. Atelectasias basales subsegmentarias. Esqueleto torácico sin lesiones.

Impresión:
Examen sin evidencias de tromboembolismo pulmonar. Condensación basal derecha. Leve derrame pleural.